TC de tórax

Hallazgos:
Gran masa mediastínica que ocupa los espacios supraortico, paratraqueal y subcarinal. La masa comprime la arteria pulmonar derecha y ocluye el bronquio izquierdo, rodea al esófago el cual muestra dilatación proximal. Se observa además invasión tumoral intraluminal de la vena pulmonar superior derecha y aurícula izquierda. Estenosis de la vena cava superior, la que permanece permeable. Hay hipertrofia de arterias bronquiales y la masa es hipervascular. Masa pulmonar del lóbulo medio, en continuidad con la mediastínica recién descrita, Nódulos satélites en el lóbulo superior derecho de hasta 24mm. Signos de edema pulmonar de todo el campo derecho. Adenopatías mediastínicas superiores y cervical inferior izquierda de hasta 20mm. En cortes abdominales se observan lesiones hipodensas hepáticas de hasta 11mm. No se observan lesiones suprarrenales. Se logra adecuado contraste a nivel de arteria pulmonar y ramas segmentarias. No se observan defectos de llene sugerentes de trombos. Arteria pulmonar a nivel de la bifurcación de calibre normal. Cámaras cardiacas de tamaño normal, sin desviación de septo y con relación VD/VI menor a 1. Pulmones bien insuflados. No se observa derrame pleural ni neumotórax

Impresión diagnóstica:
Examen negativo para tromboembolismo pulmonar. Gran masa pulmonar derecha y mediastinica sugerente de neoplasia broncogénica avanzada. El tumor es marcadamente hipervascular. Oclusión del bronquio principal izquierdo. Edema pulmonar derecho. Adenopatías mediastínicas y cervicales inferiores. Lesiones hepáticas hipodensas.